TOMOGRAFÍA COMPUTADA DE TÓRAX

DESCRIPCIÓN DE HALLAZGOS:
Árbol tráqueo-bronquial principal permeable. Se observan algunas imágenes con atenuación en vidrio esmerilado parcheadas en ambos lóbulos inferiores, mayor a derecha, y de mayor magnitud que en estudio previo. Han aparecido algunas opacidades de relleno alveolar en el segmento basal posterior del lóbulo inferior izquierdo, asociado a bronquiectasias cilíndricas. No se observa imágenes de condensación ni nódulos sospechosos, en especial el nódulo del lóbulo superior derecho ya no es visible. Bandas atelectásicas lingulares. No se observa derrame pleural ni pericárdico. Corazón de tamaño normal. Grandes vasos mediastínicos de calibre y trayecto conservados. Ateromatosis calcificada aórtica y de vasos coronarios. No se observan linfonodos mediastínicos aumentados de tamaño. Esqueleto torácico sin lesiones traumáticas ni infiltrativas evidentes. En lóbulo tiroideo izquierdo, se observa una lesión hipodensa bien delimitada de 11 mm de diámetro.

IMPRESIÓN DIAGNÓSTICA:
Sin evidencia de diseminación torácica de primario conocido. Opacidades de relleno alveolar, y vidrio esmerilado basales izquierdas, que pueden estar en contexto inflamatorio-infeccioso. Ateromatosis severa calcificada aórtica y de vasos coronarios. Nódulo tiroideo izquierdo.